Informe de TC de tórax

Descripción de hallazgos:
Árbol tráqueo-bronquial principal permeable. Grandes vasos mediastínicos de trayecto y calibre normales, con placas parietales calcificadas en la aorta torácica, troncos supraoórticos y arterias coronarias. Enfisema paraseptal y centroacinar bilateral, de predominio en lóbulos superiores. Fenómenos hipoventilatorios en el aspecto posterior de ambos campos pulmonares. Nódulo en vidrio esmerilado de 7 mm en el segmento anterior del LSD. Opacidad nodular en vidrio esmerilado de 9 mm en el segmento posterior del LSD. No se observa derrame pleural. Linfonodos mediastínicos normales Corazón de tamaño normal, con leve derrame pericárdico.

Impresión diagnóstica:
Enfisema pulmonar. Nódulo pulmonar derecho en vidrio esmerilado de naturaleza indeterminada. Leve derrame pericárdico. Enfermedad ateromatosa aórtica y coronaria.